INFORME DE TC DE TÓRAX
HALLAZGOS: Examen con adecuada opacificación del tronco de la arteria pulmonar y sus ramas, sin identificarse defectos de llene compatible con trombos. Vía aérea principal permeable. Focos de condensación y de relleno alveolar que comprometen todo los lóbulos pulmonares, predominantemente los superiores. Opacidades en vidrio esmerilado parcheadas bilaterales, junto con engrosamiento septal liso difuso y de las paredes bronquiales, Atelectasias parcial de los lóbulos inferiores y subsegmentarias de los restantes lóbulos. Moderado derrame pleural bilateral, parcialmente loculado a derecha. Corazón de tamaño normal. Ateromatosis coronaria. No se observa derrame pericárdico. Grandes vasos mediastínicos de calibre normal, permeables. Ateromatosis aórtica y de vasos supraaórticos. Dilatación de las ramas arteriales pulmonares en todos los lóbulos, con calibre normal del tronco de la arteria pulmonar, mide 23 mm. Mayor tamaño y número de las adenopatías mediastínicas, miden hasta 13 mm. No se observan lesiones óseas de aspecto agresivo. Fracturas de la segunda y tercera costillas derechas, y de los cuerpos vertebrales T4 y T12, sin cambios. Sonda gástrica con extremo distal en el antro. Catéter central con extremo distal en vena cava inferior.
IMPRESIÓN: Examen sin evidencia de tromboembolismo pulmonar. Mayor extensión del compromiso pulmonar bilateral compatible con neumonía multifocal. Signos sugerentes de edema pulmonar. Moderado derrame pleural bilateral, parcialmente loculado a derecha. Adenopatías mediastínicas, de mayor tamaño y número. Resto del estudio sin cambios.